TOMOGRAFÍA COMPUTADA DE TÓRAX
HALLAZGOS: Adecuado contraste de la arteria pulmonar y sus ramas, no identificando defectos de llene categóricos en el árbol arterial pulmonar. Existe un pequeño foco de condensación en el segmento apical del lóbulo superior derecho de morfología algo cuneiforme, que si bien ha aumentado de tamaño, la rama subsegmentaria en relación a esta imagen se aprecia permeable. Incremento en densidad y similar a extensión de las opacidades pulmonares bilaterales, p.ej. en este control las opacidades periféricas en vidrio esmerilado de los lóbulos superiores actualmente en su mayoría corresponden condensaciones en bandas subpleurales. También han aumentado las imágenes de condensación en relación al segmento lingular inferior y en el lóbulo inferior izquierdo. Tronco arterial pulmonar de 29mm. Corazón de tamaño normal, con signos hipertrofia del VI. Calcificación del anillo mitral. Mínimo derrame pericárdico. Calcificaciones coronarias. Ateromatosis aórtica y de troncos supraaórticos sin cambios. Sonda enteral avanzada a abdomen. Venosa central derecha con extremo distal en vena cava superior. No se observa derrame significativo ni neumotórax. Linfonodos mediastínicos menores de 10 mm. Vía aérea principal permeable. Tubo traqueal insinuado en bronquio fuente derecho, en posición anómala. Resto sin cambios.
IMPRESIÓN DIAGNÓSTICA: Estudio torácico sin evidencia categórica de tromboembolismo pulmonar. Tubo traqueal en posición anómala, insinuado en bronquio fuente derecho. Aumento de densidad y similar extensión de las opacidades pulmonares bilaterales, actualmente predominan las imágenes de condensación. Mínimo derrame pericárdico. Resto sin cambios.